TC DE TÓRAX
HALLAZGOS: Árbol traqueo-bronquial principal permeable, con calcificación difusa de cartílagos traqueales y bronquiales. No se observan imágenes de condensación. Extenso derrame pleural derecho con áreas de engrosamiento nodular de la pleura parietal. Crecimiento biauricular. Calcificaciones en el anillo valvular mitral y en la válvula aórtica. No se observa derrame pericárdico. Ateromatosis cálcica aórtica y de arterias coronarias. Tronco de la arteria pulmonar de 37 mm de diámetro. Linfonodos mediastínicos de tamaño conservado. Esqueleto torácico sin alteraciones significativas.
IMPRESIÓN: Moderado derrame pleural derecho con áreas de engrosamiento nodular de la pleura parietal, que puede estar en contexto de diseminación secundaria, correlacionar con antecedentes. Crecimiento biauricular. Ateromatosis cálcica aórtica y de arterias coronarias. Signos de Hipertensión pulmonar.